Informe de TC de tórax

Hallazgos:
Tráquea y bronquios principales permeables. Engrosamiento pleuroparenquimatoso de los ápices, los que determinan dilatación bronquial, probablemente cicatriciales, mayor a derecha, donde se extiende a modo de pequeños engrosamientos pleurales hacia caudal en el lóbulo superior. No se identifican focos de condensación ni nódulos pulmonares sospechosos. Superficies pleurales sin alteraciones, sin derrame. Trazas de enfisema pulmonar centroacinar. Corazón de tamaño normal. No se identifica derrame pericárdico. Linfonodos paratraqueales derechos de hasta 9 mm en su diámetro menor. No hay presencia de otras adenopatias mediastinicas. Grandes vasos de calibre y trayecto conservados. Esqueleto torácico visible sin alteraciones.

Impresión diagnóstica:
Engrosamientos pleuroparenquimatosos biapicales, pudieran ser cicatriciales.